TC de tórax

Hallazgos:
Tráquea y bronquios principales permeables. Pequeñas irregularidades nodulares parietales en la tráquea superior, conocidas, sin cambios. Nódulos pulmonares bilaterales menores de 5 mm, sin cambios significativos de tamaño respecto a controles previos. No se identifica aparición de otros nódulos. No han aparecido focos de condensación. Persiste mínimo engrosamiento septal liso en los lóbulos superiores, inespecífico. No se observa derrame pleural. Corazón de tamaño normal. No ha aparecido derrame pericárdico. Grandes vasos mediastínicos de calibre normal. No han aparecido adenopatías. Algunas calcificaciones en linfonodos paratraqueales e hiliares izquierdos. No han aparecido lesiones agresivas en el esqueleto torácico. Nódulo tiroideo izquierdo sin cambios. Pequeña hernia hiatal por deslizamiento.

Impresión:
Control de nódulos pulmonares bilaterales, sin cambios respecto a estudios previos. Resto estudio sin variaciones.